Informe de TC de tórax
Hallazgos: Árbol tráqueo-bronquial principal permeable. Pulmones bien insuflados, sin imágenes de condensación ni nódulos. Grandes vasos mediastínicos de trayecto y calibre normal. Calcificaciones aorticas y coronarias. Linfonodos mediastínicos menores de 10 mm. Corazón de tamaño normal. Superficies pleurales y pericárdica sin alteraciones. No se observa derrame pleural. Costilla cervical bilateral.
Impresión: Ateromatosis aortocoronaria.